TC DE TÓRAX

HALLAZGOS:
Árbol traqueo bronquial principal permeable. Pulmones disminuidos de volumen, presentan alteración difusa de la arquitectura caracterizado por panalización cortical de limitada extensión, con predominio basal, línea e interfases irregulares, y escasas opacidades reticulares, se asocia a bronquiectasias por tracción. Respecto a estudio previo no hay variaciones significativas. Corazón de tamaño normal, calcificación coronaria y del arco aórtico. Ganglio densamente calcificado en mediastino paratraqueal derecho. No hay derrame pleural ni pericárdico. Tronco de arteria pulmonar mide 31 mm. Fracturas costales consolidadas a derecha sin cambios.

IMPRESIÓN:
Enfermedad pulmonar difusa fibrosa, que no presentan variaciones morfológicas significativas al comparar con estudio precedente. Ateromatosis aortocoronaria. Dilatación del tronco de arteria pulmonar.